TC de tórax
Hallazgos: Tráquea y bronquios principales permeables. No se observa imagen de condensación ni nódulos sospechosos. Superficies pleurales y pericardio sin alteraciones. Corazón de tamaño normal. Grandes vasos mediastínicos de trayecto y calibre conservado. Ateromatosis calcificada aórtica leve. No se aprecian linfonodos mediastínicos aumentado de tamaño. El linfonodo prevascular descrito en estudio previo no ha variado en su forma, mide 6 mm. Esqueleto torácico sin lesiones traumáticas ni destructivas.
Impresión: Examen sin evidencias de metástasis torácica.